Hallazgos:
Examen técnicamente adecuado, con apropiada opacificación de la arteria pulmonar sus ramas. No se observan defectos de llenado de la circulación arterial pulmonar compatibles con trombos. Tronco de la arteria pulmonar de calibre normal, mide 25 mm. Restantes grandes vasos mediastínicos de calibre conservado. Catéter venoso de inserción periférica derecho, con extremo distal en vena cava superior. Cámaras cardíacas de tamaño normal, con relación VD/VI < 1. No se observa derrame pericárdico. Vía aérea principal permeable. Leve engrosamiento de las paredes bronquiales. No se observan focos de condensación ni nódulos de aspecto sospechoso de parénquima pulmonar. Atelectasia lobar inferior izquierda y atelectasia parcial del lóbulo inferior derecho. Leve derrame pleural derecho con densidad de agua, sin signos de loculación. Derrame pleural izquierdo laminar residual. No se observa engrosamiento ni realce de las hojas pleurales. Drenaje de tipo pigtail con extremo distal situado en receso costodiafragmático posterior izquierdo. No se observan linfonodos mediastínicos aumentados de tamaño. Nódulo tiroideo derecho de 9 mm. Esqueleto torácico sin lesiones de aspecto agresivo. Fractura por aplastamiento con acuñamiento anterior de cuerpo vertebral T9. Sonda enteral con extremo distal en cuerpo gástrico.

Impresión:
Sin evidencia de tromboembolismo pulmonar. Leve derrame pleural derecho y laminar izquierdo, sin signos de loculación. Atelectasia total del LII y parcial del LID. Pequeño nódulo tiroideo derecho.